Tomografía computada de tórax

Descripción de hallazgos:
Árbol tráqueo-bronquial principal permeable. Grandes vasos mediastínicos de trayecto y calibre normal. Numerosos nódulos pulmonares bilaterales (al menos 18 en el pulmón derecho y 6 en el pulmón izquierdo). Dos de ellos no eran visibles en control previo, uno de 3 mm de diámetro en el segmento basal posterior del lobulo inferior izquierdo y el otro de 2,4 mm de diámetro en el segmento apicoposterior del lobulo superior izquierdo. En el segmento anterior del lobulo superior derecho un nódulo de 3 mm de diámetro era casi imperceptible en control previo (1 mm). Los restantes nódulos pulmonares no presentan variaciones. Imágenes aisladas de enfisema centroacinar. No se observa derrame pleural. No se observa linfonodos mediastínicos aumentados de tamaño. Corazón de tamaño normal.

Impresión diagnóstica:
Aumento de tamaño de un nódulo del lobulo superior derecha y aparición de dos nuevos nódulos en el pulmón izquierdo. Resto sin variaciones.